Tomografía computada de tórax

Descripción de hallazgos:
Árbol traqueo-bronquial principal permeable. No se identifica imágenes de condensación. Atelectasias lineales bibasales. Nódulos subpleurales en el segmento anterior del lóbulo superior derecho de 4 mm (imagen 88) y la língula (imagen 212) posiblemente linfonodos intrapulmonares. Derrame pleural laminar izquierdo. Corazón globalmente aumentado de tamaño de forma leve. Tronco de la arteria pulmonar aumentado de calibre, mide 33 mm. No se observa linfonodos mediastínicos aumentados de tamaño. Algunos linfonodos calcificados hiliares izquierdos Cambios degenerativos en columna dorsal. No se observa lesiones infiltrativas ni destructivas evidentes.

Impresión:
Dilatación del tronco de la arteria pulmonar. Leve cardiomegalia.